INFORME DE TC DE TÓRAX
DESCRIPCIÓN DE HALLAZGOS: Árbol traqueo-bronquial principal permeable. Focos de vidrio esmerilado en el pulmón izquierdo a nivel de del lóbulo ápico posterior e inferior, asociado a atelectasia de los segmentos basales ipsilaterales y derrame pleural en intercisural del leve cuantía. Mínimo neumotórax izquierdo. El pulmón derecho presenta focos de vidrio esmerilado nivel apical y atelectasias finas basales. Corazón de tamaño normal. Pericardio sin alteraciones. Grandes vasos mediastínicos de trayecto y calibre normales. No se observan linfonodos mediastínicos aumentados de tamaño. Esqueleto torácico sin lesiones traumáticas ni infiltrativas evidentes.
IMPRESIÓN: Focos de contusión pulmonar en ambos lóbulos del pulmón izquierdo, asociado a atelectasia de los segmentos basales. Derrame pleural y neumotórax izquierdo. Foco de vidrio esmerilado a nivel apical pulmonar derecho, que puede corresponder también a contusión pulmonar, con atelectasias finas basales.